Informe de TC de tórax

Hallazgos:
Vía aérea principal permeable. Persiste opacidad parenquimatosa periférica triangular con retracción en el lóbulo inferior derecho sin cambios. Opacidades lineales en el segmento posterior del lóbulo superior derecho, asociadas a retracción del parénquima adyacente, incurvación de las estructuras broncovasculares y disminución de volumen. Han desaparecido los nódulos pulmonares sólidos y cavitados superiores derechos. Persisten los nódulos basales izquierdos (3) y basales derechos (2) sin cambios. No han aparecido nuevos nódulos. No se observa derrame pleural ni neumotórax. Grandes vasos mediastínicos de calibre normal. El tronco arteria pulmonar mide 23 mm, aorta ascendente 28 mm y descendente 25 mm. Pequeñas placas calcificadas en arco aórtico. Corazón de tamaño normal. Calcificaciones en arterias coronarias. Linfonodos mediastínicos de tamaño normal.

Impresión:
Desaparición de nódulos pulmonares superiores derechos. Pequeños nódulos pulmonares bibasales sin cambios. Fenómenos atelectásicos pulmonares derechos, posiblemente secuelares. Ateromatosis calcificada aórtica y coronaria.